Tomografía computada de tórax

Hallazgos:
No observo calcificaciones valvulares aórticas. Calcificación severa de los tres vasos coronarios. Calcificación leve de la aorta ascendente, moderada del arco aórtico y moderada de la aorta descendente. La aorta ascendente tiene un diámetro aproximado de 36 mm, el arco aórtico 28 mm y la aorta descendente 26 mm, sin dilataciones aneurismáticas. Corazón de tamaño conservado, no hay derrame, engrosamiento ni calcificación del pericardio. No observo contacto de estructuras cardíacas o vasculares mediastínicas con la pared posterior del esternón. Las imágenes del abdomen superior muestran colelitiasis y excreción renal del medio de contraste. Vía aérea central permeable. Pulmones expandidos, sin opacidades intersticiales, ni imágenes de consolidación.

Impresión diagnóstica:
Ateromatosis aorto coronaria. Colelitiasis.